Informe de TC de tórax

Descripción de hallazgos:
Árbol traqueo-bronquial principal permeable. Enfisema centrolobulillar y paraseptal de predominio apical. Los pequeños nódulos calcificados y nódulo paracisural poligonal en el borde posterior de segmento lateral del LM, no presentan cambios de morfología o tamaño respecto al estudio previo. Superficies pleurales y pericardio sin alteraciones. Corazón de tamaño normal. Grandes vasos mediastínicos de trayecto y calibre normales. Placas de ateroma en aorta torácica y segmentos visibles de la aorta abdominal. Cambios degenerativos de la columna dorsal. Pequeños nódulos hepáticos hipodensos con aspecto de quistes, sin cambios con respecto a examen previo.

Impresión:
Enfisema pulmonar. Nódulos pulmonares sin cambios respecto a examen previo. Ateromatosis de la aorta torácica y abdominal.